INFORME DE TC DE TÓRAX

HALLAZGOS:
Examen técnicamente adecuado, con buena opacificación de la arteria pulmonar y sus ramas. Defecto oclusivo en una rama subsegmentaria en lateral del LM. Defecto lineal no oclusivo de rama subsegmentaria anterior del LSD. Tronco de la arteria pulmonar de 30 mm de diámetro. Cámaras cardiacas de tamaño conservado, con relación VD/VI < 1. Grandes vasos mediastínicos sin alteraciones. Placas de ateroma parcialmente calcificadas parietales y en troncos supraaórticos No se observan linfonodos mediastínicos aumentados de tamaño. Superficies pleurales y pericardio sin alteraciones. Árbol traqueo-bronquial principal permeable. Pulmones adecuadamente insuflados, sin imágenes de condensación. No se observan nódulos mayores de 4 mm. Esqueleto torácico sin lesiones traumáticas ni infiltrativas evidentes. Pequeña hernia hiatal por deslizamiento.

IMPRESIÓN DIAGNÓSTICA:
Tromboembolismo pulmonar en ramas subsegmentarias del campo derecho, no hay signos de sobrecarga VD. Aumento de calibre del tronco de la arteria pulmonar, que puede traducir hipertensión pulmonar. Ateromatosis mixta aórtica y de troncos supraaórticos.